Informe de TC de tórax

Hallazgos:
Sonda enteral con su extremo distal en estomago Traquea y bronquios principales de calibre conservado Aorta, arteria pulmonar y vasos supraaórticos de calibre conservado y permeables. Condensaciones atelectásicas de ambos lóbulos inferiores con disminución de volumen y broncograma aéreo Moderado derrame pleural bilateral, mayor a derecha No se observa neumotórax Cavidades cardiacas de tamaño normal No se observan linfonodos mediastinicos aumentados de tamano Rasgo de fractura transverso escapular derecho

Impresión:
Condensaciones atelectassicas basales bilaterales Moderado derrame pleural bilateral Rasgo de fractura transverso escapular derecho